INFORME DE TC DE TÓRAX

DESCRIPCIÓN DE HALLAZGOS:
Tronco de arteria pulmonar y sus ramas derecha e izquierda de calibre conservado y permeables hasta ramas segmentarias. Aorta de calibre conservado con presencia de presencia de placas ateromatosas calcicas y trombo mural que se extiende desde la aorta ascendente, con estenosis menor a 40%. No hay evidencias de flap de disección. Ulcera penetrante en aorta descendente. Como variante antomica arteria vertebral izquierda se origina de arco aortico. Traquea y bronquios principales de calibre conservado y permeables. Corazón de tamaño normal Parénquima pulmonar de adecuada transparencia. No se observa nodulos ni condensaciones. No se observa derrame plerual ni neumotórax

IMPRESIÓN:
Extensa enfermedad ateromatosa calcica de aorta toracica ascedente, arco aortico y aorta descedente con estenosis menor a 40%, con presencia de trombo mural en aorta ascendente y descendente y úlcera penetrante de aorta descendente.